TOMOGRAFÍA COMPUTADA DE TÓRAX

DESCRIPCIÓN DE HALLAZGOS:
Árbol traqueo-bronquial principal permeable. Atelectasias subsegmentarias bibasales, mayores a derecha. No se observan imágenes de condensación ni nódulos sospechosos. Leve derrame pleural derecho. Corazón de tamaño normal. Grandes vasos mediastínicos de trayecto y calibre normales. Ateromatosis cálcica aorto-coronaria y de vasos supraaórticos. Reservorio de quimioterapia en hemitórax derecho, con catéter venoso central con extremo distal insinuado en aurícula derecha. Adenopatías paratraqueral inferior izquierda, retrocrural, otra pequeña en la cadena mamaria interna a izquierda y otra paraesofágica casi a nivel diafragmático, de hasta 12 mm en su eje mayor. Barras de fijación con tornilos transpediculares entre los segmentos T9 y L1. Lesión lítica agresiva con componente de partes blandas en el cuerpo vertebral de T11. Además se aprecian otras lesiones líticas agresivas en los arcos posteriores de las 10° y 11° costillas derechas y 8° izquierda, y escapular derecha, esta última de 40 mm. Todas impresionan implantes secundarios. Pequeño rasgo de fractura en el arco posterior de la 11° costilla derecha, lateral a la lesión lítica previamente descrita. Cambios degenerativos de columna dorsal.

IMPRESIÓN DIAGNÓSTICA:
Atelectasias subsegmentarias bibasales. Leve derrame pleural derecho. Adenopatías mediastínicas, inespecíficas. Lesiones líticas óseas de aspecto de implantes secundarios en cuerpo vertebral de T9, arcos costales posteriores inferiores y escapular derecha. Fractura del arco posterior de la 11° costilla derecha. Ateromatosis aorto-coronaria y de vasos supraaórticos.